TC de tórax

Hallazgos:
Árbol traqueo-bronquial principal permeable. No se observa condensación ni nódulos pulmonares sospechosos. Corazón de tamaño normal. Grandes vasos mediastínicos de trayecto y calibre normales. En la región superior del mediastino se observan linfonodos levemente aumentados de tamaño, de hasta 9 mm, que no presentan cambios significativos. Nódulo tiroideo izquierdo. Esqueleto torácico sin lesiones de aspecto infiltrativo evidentes. Reservorio de quimioterapia en región pectoral derecha con extremo distal de catéter en vena cava superior.

Impresión:
Examen sin evidencias de diseminación secundaria intratorácica. Nódulo tiroideo izquierdo.